Hallazgos:
Árbol traqueo-bronquial principal permeable. No se observa focos de condensación. Patrón intersticial caracterizado por engrosamiento septal inter e intralobulillar bilateral distribución periférica y peribroncovascular, sin claro gradiente craneocaudal, asociado a bronquiolectasias por tracción, áreas de esmerilado parcheado y algunos lobulillos de menor densidad que pudieran corresponder a zonas de atrapamiento aéreo. No se observa panalización. En estas condiciones no se observan nódulos mayores a 4 mm Corazón de tamaño normal, pericardio fino. Grandes vasos mediastínicos de trayecto y calibre normales. Linfonodos mediastínicos paratraqueales superiores derechos e inferiores bilaterales, supraaórticos y subcarinales de hasta 15 mm en su eje menor Esqueleto torácico sin lesiones traumáticas ni infiltrativas evidentes Reservorio subcutáneo pectoral derecho con catéter con extremo distal en vena cava superior.

Impresión:
Enfermedad intersticial difusa con patrón inconsistente con UIP. Entre los diagnósticos diferenciales considerar neumonitis por hipersensibilidad y enfermedad pulmonar asociada a colagenopatía. Adenopatías mediastínicas.